Descripción de hallazgos:
Examen técnicamente adecuado, con buena opacificación de la arteria pulmonar y sus ramas. No se observan defectos de llene en el árbol arterial pulmonar compatibles con tromboembolismo. El tronco de la arteria pulmonar mide 32 mm diámetro con una relación aorto-pulmonar normal. Corazón aumentado de tamaño, con relación VD/V1 menor a 1. Leve dilatación auricular derecha. No se observa derrame pericárdico. Marcapaso bicameral con extremos distales de electrodos en la aurícula y ventrículo derecho que evidencian perforación subpericárdica. No se observa edema ni colecciones. Aorta de calibre normal, con placas de ateroma calcificadas parietales. Grandes vasos mediastínicos de calibre normal Derrame pleural bilateral, de moderada cuantía, mayor a derecha. Árbol traqueo-bronquial principal permeable. Moderado engrosamiento intersticial periférico y central de carácter congestivo. Vidrio esmerilado peribroncovascular asociado. No se observan focos de condensación. Atelectasias pasivas de lóbulos inferiores. Atelectasia subsegmentaria medial del lóbulo medio y lingular. No se observan adenopatías. Linfonodos mediastínicos calcificados. En el esqueleto torácico no se identifica lesiones destructivas. Cambios degenerativos dorsolumbares. Alteración estructural hepática que probablemente corresponda a DHC segmento visible del abdomen.

Impresión:
Examen sin evidencias de TEP. Engrosamiento intersticial pulmonar bilateral de aspecto congestivo. Derrame pleural bilateral. Leve dilatación de la arteria pulmonar. Cardiomegalia, con dilatación auricular derecha. Ateromatosis aortocoronaria.